TC DE TÓRAX
HALLAZGOS: Vía aérea principal permeable. No se observa focos de condensación ni nódulos pulmonares mayores de 4 mm. No se observa derrame pleural. Grandes vasos mediastínicos permeables y de calibre conservado. Placas de ateroma parcialmente calcificadas parietales aórticas y en troncos supraaórticos. Corazón de tamaño normal. Linfonodos mediastínicos de tamaño normal. No se observa adenopatías hiliares ni axilares. Pequeña hernia hiatal por deslizamiento. Pequeño nódulo hipodenso tiroideo izquierdo de 7 mm. Nódulo con densidad tejido adiposo en el espesor del músculo subescapular compatible con lipoma. Esqueleto torácico sin lesiones destructivas.
IMPRESIÓN DIAGNÓSTICA: Sin evidencias de diseminación secundaria torácica. Ateromatosis aórtica. Pequeña hernia hiatal.